Hallazgos: Árbol tráqueo-bronquial principal permeable. Marcado engrosamiento de las paredes bronquiales del lóbulo inferior izquierdo, con presencia de tapones mucosos distales, asociado a opacidades en vidrio esmerilado y disminución del volumen lobar. Opacidades lineales subpleurales bilaterales de predominio basal, inespecífico. No se observan focos de condensación ni nódulos pulmonares sospechosos Pericardio sin alteraciones. No se identifica derrame pleural significativo. Grandes vasos mediastínicos de calibre conservado. Placas de ateroma calcificadas del arco aórtico, aorta descendente y de vasos supra aórticos. Corazón aumentado de tamaño. Calcificaciones en el plano valvular aórtico. No se observan adenopatías mediastínicas. Esqueleto torácico sin lesiones óseas traumáticas ni infiltrativas evidentes. Severos cambios degenerativos en columna dorsal.
Impresión diagnóstica: Cambios de aspecto inflamatorio- infeccioso de la vía aérea distal del lóbulo inferior izquierdo. Ateromatosis aórtica y de vasos supraaórticos.